TC DE TÓRAX

HALLAZGOS:
Examen técnicamente adecuado, con buena opacificación de la arteria pulmonar y sus ramas. No se observan defectos de llene en el árbol arterial pulmonar compatibles con trombos. Tronco de la arteria pulmonar de 27 mm de diámetro. Cámaras cardiacas de tamaño conservado, con relación VD/VI < 1. No se observa derrame pericárdico. Grandes vasos mediastínicos sin alteraciones. No se observan linfonodos mediastínicos aumentados de tamaño. Superficies pleurales sin alteraciones. Árbol traqueo-bronquial principal permeable. Enfisema paraseptal sustancial y centrolobulillar moderado. Múltiples focos de opacidades en vidrio esmerilado, de distribución periférica, que compromete de todos los lóbulos, con foco de condensación hacia las bases, en donde se observan algunas áreas de respeto sub pleural. Cambios degenerativos en columna dorsal y cervical.

IMPRESIÓN:
Examen sin evidencias de tromboembolismo pulmonar. Hallazgos compatibles con patrón típico de neumonía por COVID 19. Enfisema pulmonar.